Descripción de hallazgos: Catéter venoso derecho con su extremo distal en la vena cava superior y catéter de Swan Ganz con su extremo distal en la arteria pulmonar interlobar insinuada a segmento superior del LID. Sonda enteral con extremo distal en estomago. El derrame pleural bilateral ha disminuido significativamente al comparar con examen anterior en relación a tubos de drenaje multipropósitos bilaterales orientados hacia posterior, con sus extremos distales en la base derecha y en el tercio medio del hemotórax izquierdo. Tubo endotraqueal bien situado. Grandes vasos mediastínicos de trayecto y calibre normal. Pulmones disminuidos de volumen. Atelectasias bibasales posteriores Engrosamiento bronquial, cisural, de septos interlobulillares bilateral y aumento de atenuación en vidrio esmerilado, con algunas opacidades nodulares de distribución centrolobulillar No se observa linfonodos mediastínicos aumentados de tamaño. Corazón aumentado de tamaño, sin evidentes imágenes de vegetaciones valvulares.
Impresión: Signos de edema pulmonar. Leve derrame pleural bilateral. Atelectasias bibasales.